TC de tórax
Hallazgos: Vía aérea principal permeable, con secreciones en los bronquios fuentes y oclusión del bronquio lobar inferior derecho. Engrosamiento difuso de las paredes bronquiales. Atelectasia completa del lóbulo inferior derecho y de gran parte del lóbulo inferior izquierdo. También hay atelectasia parcial del lóbulo medio. Leve derrame pleural bilateral. No se observa neumotórax. Grandes vasos mediastínicos de calibre conservado. Calcificaciones parietales aórticas y en los troncos supraaórticos. Corazón de tamaño normal. Extensas calcificaciones en arterias coronarias. No se observa derrame pericárdico. Tiroides aumentada de tamaño, con nódulos bilaterales, con calcificaciones gruesas. Linfonodos paratraqueales superiores e inferiores derechos, paratraqueales inferiores izquierdos, subaórticos y subcarinales levemente aumentados de tamaño hasta 11 mm. Secuelas de fracturas costales anteriores derechas. No se observa lesiones óseas infiltrativas. Calcificación de la pared vesicular y cálculo calcificado en el lumen vesicular. Catéter yugular derecho con extremo distal en vena cava superior.
Impresión: Atelectasia de los lóbulos inferiores, con signos de obstrucción bronquial por secreciones del lóbulo inferior derecho. Leve derrame pleural bilateral. Adenopatías mediastínicas. Bocio nodular. Ateromatosis aortocoronaria. Colelitiasis y vesícula en porcelana.